TC DE TÓRAX

HALLAZGOS:
No se identifica focos de condensación ni nódulos sospechosos. Atelectasia parcial de los segmentos basales del lóbulo inferior derecho. Leve derrame pleural derecho con densidad agua. Neumotórax laminar derecho. Corazón de tamaño normal. Líquido pericárdico laminar. Calcificaciones coronarias. Grandes vasos mediastínicos de calibre normal. El tronco de la arteria pulmonar mide 29 mm. Ateromatosis cálcica del arco aórtico, vasos supraaórticos y aorta descendente. No se observan adenopatías mediastínicas. Fractura del arco costal lateral de la 7ª costilla derecha no desplazada, 2 rasgos de fractura en arco posterior y lateral de 8ª y 9ª costilla derechas, las fracturas laterales cabalgadas y las posteriores levemente desplazadas. Fractura consolidada del octavo arco costal posterior derecho. Calcificaciones puntiformes mamarias a derecha. Nódulo exofítico hipodenso renal izquierdo, posiblemente quiste.

IMPRESIÓN DIAGNÓSTICA:
Leve derrame pleural y neumotórax laminar a derecha. Fracturas costales de las 7ª, 8ª y 9ª costilla derechas, las dos últimas en dos puntos, uno de ellos cabalgado. Ateromatosis aortocoronaria.